Hallazgos: Examen técnicamente adecuado, con opacificación óptima del tronco de la arteria pulmonar y sus respectivas ramas. No se observan defectos de llene a nivel de las circulación pulmonar sugerentes de trombos. Aumento de tamaño del VI, mide aproximadamente 57 mm, con adecuada relación ventrículo derecho/ventrículo izquierdo (< 1). Grandes vasos mediastínicos de calibre y trayecto normal. La aorta ascendente mide 31 mm y el tronco de la arteria pulmonar mide 27 mm. Ateromatosis cálcica del origen de la subclavia izquierda, aorta y arterias coronarias. Árbol traqueo bronquial principal permeable. No se observan nódulos pulmonares sospechosos, focos de condensación, derrame pleural ni neumotórax. Atelectasia parcial lingular, con una pequeña imagen nodular calcificada en su interior. Moderado enfisema centrolobulillar y paraseptal de predominio apical. No se observa linfonodos mediastínicos aumentados de tamaño. No se observan lesiones destructivas en el esqueleto torácico. Imagen nodular posterior en el LD de la glándula tiroides.
Impresión: Examen sin evidencia de TEP. Dilatación ventricular izquierda. Enfisema pulmonar. Ateromatosis cálcica aórtica, coronaria y del origen de la subclavia izquierda.